TOMOGRAFÍA COMPUTADA DE TÓRAX
HALLAZGOS: Se observa en el tercio distal del esófago y en la unión gastroesofágica un engrosamiento parietal segmentario de aprox 12 cm de longitud, circunferencial y estenosante, cuyas paredes presentan realce heterogéneo, con hipercaptación de la superficie mucosa, contacta la pared posterior del bronquio fuente izquierdo, se asocia a dilatación de los segmentos proximales, los cuales presentan contenido líquido. Árbol tráqueo bronquial principal permeable. No se observa focos de condensación. Nódulo subpleural de 5 mm en el segmento basal posterior del lóbulo inferior izquierdo (imagen 263). Mínimo enfisema paraseptal de predominio en los lóbulos superiores. Corazón de tamaño normal. Calcificaciones en arterias coronarias. Grandes vasos mediastínicos de calibre y trayecto normales. El tronco de la arteria pulmonar mide 30 mm. Adenopatías subcarinales, hiliares bilaterales mayores a izquierda, paraesofágicas y retrocrurales derechas e infradiafragmáticas aumentadas de tamaño, de hasta 19 mm. Esqueleto sin lesiones destructivas. Secuelas de fracturas costales izquierdas. Pequeño nódulo hipodenso tiroideo derecho.
IMPRESIÓN DIAGNÓSTICA: Engrosamiento parietal de aspecto neoplásico del esófago distal y de la unión gastroesofágica. Adenopatías mediastínicas, hiliares y subdiafragmáticas múltiples. Pequeño nódulo pulmonar basal izquierdo, de naturaleza indeterminada. Mínimo enfisema pulmonar. Ateromatosis coronaria.